TC de tórax

Hallazgos:
Árbol traqueo-bronquial principal permeable. Pulmones sin imágenes de condensación. Nódulo pulmonar sólido ubicado en segmento apical del lóbulo superior derecho, mide 5 mm (imagen 85). Superficies pleurales y pericardio sin alteraciones. Corazón de tamaño normal. Grandes vasos mediastínicos de trayecto y calibre normales. Ateromatosis segmento calcificada aórtica y de troncos supraaórticos. No se observa linfonodos mediastínicos aumentados de tamaño. No se observa lesiones óseas infiltrativas. Pequeña hernia hiatal por deslizamiento. Reservorio de quimioterapia en pared torácica anterior derecha, con extremo distal de catéter en vena cava superior. Muy pequeños nódulos hipodensos tiroideos derechos.

Impresión:
Nódulo pulmonar sólido en lóbulo superior derecho de naturaleza indeterminada, sin cambios significativos respecto a estudio previo. Ateromatosis aórtica. Pequeña hernia hiatal. Pequeños nódulos tiroideos.